Informe de TC de tórax

Hallazgos:
Se logra adecuado contraste a nivel de arteria pulmonar y ramas segmentarias. No se observan defectos de llene sugerentes de trombos. Arteria pulmonar a nivel de la bifurcación de calibre normal. Cámaras cardiacas de tamaño normal, sin desviación de septo y con relación VD/VI menor a 1. Árbol tráqueo-bronquial principal permeable. Se observa mayor número y tamaño de los nódulos sólidos en el espesor del parénquima pulmonar de distribución aleatoria sugerente de de implantes secundarios. Atelectasias segmentarias basales posteriores, bilaterales. Derrame pleural moderado a izquierda y leve a derecha. No se observa linfonodos mediastínicos aumentados de tamaño. Múltiples lesiones hiperdensas redondeadas, algunas con centro hipodenso en los cuerpos vertebrales, clavicula derecha y cuerpo esternal. Catéter con reservorio de quimioterapia, con extremo distal en vena cava superior.

Impresión:
Examen negativo para tromboembolismo pulmonar. Aumento de tamaño y número de las lesions secundarias pulmonares. Atelectasias basales bilaterales. Derrame pleural bilateral, algo mayor a izquierda.